TC de tórax

Hallazgos:
Se logra adecuada opacificación de arteria pulmonar y sus ramas segmentarias. Existen defectos de llenado luminales ocupando las arterias para los segmentos basales posterior y lateral del lóbulo inferior izquierdo. Arteria pulmonar a nivel de la bifurcación de calibre normal (27 mm). Cámaras cardiacas de tamaño normal, con relación VD/VI menor a 1, sin desviación septal. Grandes vasos mediastínicos de trayecto y calibre normales. Árbol tráqueo-bronquial principal permeable. Pulmones regularmente insuflados, sin imágenes de condensación. No se observa derrame pleural. No se observa linfonodos mediastínicos aumentados de tamaño.

Impresión:
TEP segmentario posterior y lateral del LII, sin signos de sobrecarga ventricular derecha.